Hallazgos:
Árbol traqueo bronquial principal permeable. Atelectasia parcial de los lóbulos inferiores. No se observan nódulos pulmonares sospechosos. Derrame pleural bilateral de moderada cuantía, mayor a izquierda, con densidad cercana al agua. Aumento de tamaño del ventrículo izquierdo. Calcificaciones en arterias coronarias. Signos de cirugía de revascularización miocárdica. Grandes vasos mediastínicos de trayecto y calibres normales. El tronco de la arteria pulmonar mide 28 mm y la aorta ascendente mide 38 mm. Placas ateromatosas calcificadas en aorta torácica. No se observa linfonodos mediastínicos mayores a 10 mm. Cambios degenerativos de columna dorsal. Alambres de esternotomía continuos.

Impresión diagnóstica:
Derrame pleural bilateral moderado, mayor a izquierda asociado a atelectasia de los lóbulos inferiores. Dilatación ventricular izquierda. Ateromatosis aortocoronaria.